TOMOGRAFÍA COMPUTADA DE TÓRAX
HALLAZGOS: Árbol traqueo-bronquial principal permeable. Pulmones adecuadamente insuflados, sin imágenes de condensación ni nódulos sospechosos. Superficies pleurales y pericardio sin alteraciones. Corazón de tamaño normal. Grandes vasos mediastínicos de trayecto y calibre normales. No se observan linfonodos mediastínicos aumentados de tamaño. Esqueleto torácico sin lesiones traumáticas ni infiltrativas evidentes. Nódulos tiroideos bilaterales, en lóbulo tiroideo izquierdo de hasta 10 mm. Reservorio de quimioterapia en hemitórax derecho con extremo distal en vena cava superior.
IMPRESIÓN: Examen sin signos de diseminación torácica de primario conocido. Nódulos tiroideos bilaterales.